Hallazgos: Tráquea y bronquios principales de calibre conservado y permeables. Arco aórtico y vasos supraaórticos de calibre conservado. Tronco de la arteria pulmonar de hasta 29 mm. de diámetro transverso. No se observa adenopatías mediastínicas. Foco de condensación en segmento apical del lóbulo superior derecho, que rodea el bronquio, que mide 19 mm y medía 24 mm, se asocia a una pequeña cavitación central. En este control no se visible la opacidad cavitada de 14 mm. en segmento posterior de lóbulo superior derecho y se visualiza sólo una pequeña imagen lineal de 4 mm. Un nódulo que estaba cavitado que medía 7 mm, actualmente mide 5 mm y no esta cavitada. Nódulo de 3 mm. en segmento anterior de lóbulo superior derecho, sin cambios respecto a examen previo y el de enero. En este control no son visibles el nódulo cisural de segmento posterior de lóbulo superior derecho. Nódulo del segmento anterior del LID sin cambios Patrón reticular periférico asociado a áreas de aumento de densidad en vidrio esmerilado sin predominio basal ni panalización. Pleura levemente engrosada en el lóbulo superior derecho, sin cambios respecto a examen previo. No se observa derrame pleural ni neumotórax.
Impresión diagnóstica: Foco de condensación en segmento apical de lóbulo superior derecho, de menor tamaño que en examen previo. Regresión de nódulos pulmonares y disminución de tamaño de otros visibles previamente según lo descrito. Signos de leve enfermedad intersticial sin características de UIP.